HALLAZGOS: Árbol traqueo-bronquial principal permeable. No se observan imágenes de condensación ni nódulos sospechosos. Superficies pleurales y pericardio sin alteraciones. Corazón de tamaño normal. Grandes vasos mediastínicos de trayecto y calibre normales. El tronco de la arteria pulmonar mide 21 mm No se identifican linfonodos mediastínicos aumentados de tamaño. Esqueleto óseo torácico sin lesiones de aspecto agresivo.
IMPRESIÓN: Examen sin hallazgos patológicos.